DESCRIPCIÓN DE HALLAZGOS: Árbol traqueo-bronquial principal permeable. Ascenso diafragmático y bandas atelectásicas subsegmentarias. No se observan imágenes de condensación ni nódulos mayores de 3 mm. Superficies pleurales y pericardio sin alteraciones. Corazón levemente aumentado de tamaño, a expensas de cavidades izquierdas. Grandes vasos mediastínicos de trayecto y calibre normales. Placas ateromatosas calcificadas. Adenopatías paracardíacas, la de mayor tamaño de 14 mm en su eje menor. Adenopatía subcarinal de 16 mm en el eje menor, de aspecto heterogéneo. Esqueleto torácico sin evidencia de lesiones traumáticas ni destructivas. Cambios degenerativos multisegmentarios.
IMPRESIÓN DIAGNÓSTICA: Adenopatías paracardíacas y subcarinal, sospechosas. Leve cardiomegalia.